Hallazgos: Se logra adecuado contraste a nivel de arteria pulmonar y ramas segmentarias. No se observan defectos de llene sugerentes de trombos. Arteria pulmonar a nivel de la bifurcación de calibre normal, mide 24 mm. Cámaras cardiacas de tamaño normal, sin desviación de septo y con relación VD/VI menor a 1. Árbol tráqueo-bronquial principal permeable. Grandes vasos mediastínicos de trayecto y calibre normal. Pulmones bien insuflados, sin imágenes de condensación. Nodulo sólido de 6 mm en el segmento anterior del LSI. Bandas atelectásicas subsegmentarias bibasales asociado a algunas bronquiectasias por traccion. No se observa derrame pleural. No se observa linfonodos mediastínicos aumentados de tamaño.
Impresión: Examen negativo para tromboembolismo pulmonar. Bandas atelectásicas subsegmentarias bibasales, con algunas bronquiectasias por traccion. Nódulo pulmonar de naturaleza indeterminada en el LSI